Hallazgos:
Árbol traqueo bronquial principal permeable. Foco de condensación - atelectasia de lóbulo inferior derecho. Atelectasia parcial del lóbulo inferior izquierdo y língula. Leve enfisema centrolobulillar bilateral. Aumento liso del grosor del intersticio interlobulillar. No se observa nódulos pulmonares sospechosos. Leve retículo subpleural en el lóbulo superior derecho, inespecífico. Leve derrame pleural bilateral. Corazón de tamaño normal. Grandes vasos mediastínicos de calibre y trayecto conservado. Ateromatosis calcificada aortocoronaria. Catéter venoso central izquierdo con su extremo distal insinuado en la vena cava superior. No se observa linfonodos mediastínicos mayores de 10 mm de diámetro menor. Esqueleto torácico sin lesiones traumáticas ni destructivas evidentes.

Impresión diagnóstica:
Foco de condensación - atelectasia basal derecho. Atelectasia parcial de língula y lóbulo inferior izquierdo. Enfisema pulmonar. Algunos signos de edema pulmonar. Derrame pleural bilateral leve.